Tomografía computada de tórax
Descripción de hallazgos: Examen técnicamente adecuado, con buena opacificación de la arteria pulmonar y sus ramas. No se observan defectos de llene en el árbol de la arteria pulmonar compatibles con trombos. Tronco de la arteria pulmonar de 20 mm de diámetro. Cardiomegalia con hipertrofia ventricular izquierda, con relación VD/VI < 1. Dilatación de la aorta ascendente, mide 42 mm de diámetro. Resto de los vasos mediastínicos de calibre normal. Origen común del tronco arterial braquiocefálico y la arteria carótida común izquierda, como variante de la normalidad. Pequeña placa calcificada en el origen de la arteria subclavia izquierda. No se observan linfonodos mediastínicos aumentados de tamaño. Superficies pleurales y pericardio sin alteraciones. Árbol traqueo-bronquial principal permeable. Pequeño divertículo traqueal posterolateral derecho. Opacidades parenquimatosas en vidrio esmerilado redondeadas de predominio periférico, parcialmente confluentes que comprometen todos los lóbulos pulmonares. Leve espondilosis dorsal. No se observan lesiones óseas de aspecto traumático o agresivo. Disminución de la densidad hepática en forma difusa, compatible con infiltración grasa.
Impresión diagnóstica: Examen sin hallazgos sugerentes de tromboembolismo pulmonar. Tomografía compatible con neumonía con patrón típico para COVID-19. Cardiomegalia con hipertrofia ventricular izquierda. Dilatación de la aorta ascendente. Leve espondilosis dorsal. Esteatosis hepática.